DESCRIPCIÓN DE HALLAZGOS: Adecuado contraste de la arteria pulmonar y sus ramas. No se observa defectos de llene sugerentes de trombos. Corazón de tamaño normal. Mínimo derrame pericárdico. Aorta torácica de calibre normal. Linfonodos mediastínicos de tamaño normal. No se observa derrame pleural significativo. Vía aérea central permeable. No se observa focos de condensación ni nódulos sospechosos. Atelectasias bibasales. Esqueleto torácico sin lesiones destructivas.
IMPRESIÓN DIAGNÓSTICA: Sin evidencias de tromboembolismo pulmonar.